TOMOGRAFÍA COMPUTADA DE TÓRAX

ANTECEDENTES CLÍNICOS:
Cáncer de mama. Se dispone del 2 de octubre de 2019 para comparar.

DESCRIPCIÓN DE HALLAZGOS:
Tráquea y bronquios permeables. Múltiples nódulos y masas pulmonares. Las dos de mayor tamaño en relación a las suturas persisten similares p.ej. la masa en relación a la sutura del lóbulo superior izquierdo que medía 57 x 37, actualmente mide 59 x 37 mm y en el lóbulo superior derecho que medía 35 x 28 mm, actualmente mide 34 x 27 mm. Sin embargo muchas de las lesiones han crecido de tamaño, p.ej. las dos lesiones del segmento apical de lóbulo superior derecho (imagen 61), que en control previo se encontraban adyacentes, actualmente tienden a confluir y miden en su conjunto 42 mm. También han aumentado de tamaño numerosos nódulos, p.ej. algunos nódulos del segmento lateral y anterior del lóbulo inferior derecho que antes medían hasta 3 mm (imágenes 89, 91 y 132), actualmente miden 7 y 10 mm respectivamente. Otros nódulos en el lóbulo inferior izquierdo que antes medían hasta 6 mm, actualmente miden al menos 9 mm (imágenes 101, 129, 130, 171). También han aparecido nuevas lesiones nodulares, destacando una de mayor tamaño adyacente a la cisura mayor en el segmento lateral del lóbulo medio que mide 22 mm (imagen 108), Superficie pleural sin alteraciones. Leve derrame pericárdico. Aorta torácica y arteria pulmonar de calibre conservado. La masa de mayor tamaño apical izquierda compromete ramas de la arteria pulmonar. Vía venosa en tronco venoso braquiocefálico derecho. Corazón de tamaño normal. Persisten las adenopatías mediastínicas e hiliares, que no han variado significativamente. Pequeña imagen lítica en manubrio esternal, sin cambios. Resto del esqueleto torácico sin nuevas lesiones evidentes.

IMPRESIÓN:
Múltiples nódulos pulmonares bilaterales, que en su mayoría han aumentado de tamaño y número respecto a estudio previo, aunque las dos masas de mayor tamaño permanecen estables. Adenopatías mediastínicas estables. Leve derrame pericárdico.